TOMOGRAFÍA COMPUTADA DE TÓRAX

DESCRIPCIÓN DE HALLAZGOS:
Examen técnicamente adecuado, con buena opacificación de la arteria pulmonar y sus ramas. No se observan defectos de llene en el árbol arterial pulmonar compatibles con trombos. Tronco de la arteria pulmonar de 27 mm de diámetro. Relación VD/VI < 1. Ambos valores en rango normal. Grandes vasos mediastínicos sin alteraciones. Catéter venoso a nivel yugular interno derecho. Cavidades cardiacas prominentes, en especial la aurícula izquierda. No se observa derrame pericárdico. No se observan linfonodos mediastínicos aumentados de tamaño. Sonda enteral avanzada hasta el estómago. Moderado derrame pleural bilateral. Árbol traqueo-bronquial principal permeable. Condensaciones atelectásicas en los lóbulos inferiores. Esqueleto torácico sin lesiones.

IMPRESIÓN DIAGNÓSTICA:
Examen sin evidencias de tromboembolismo pulmonar. Moderado derrame pleural bilateral. Condensaciones atelectásicas en los lóbulos inferiores.